TC de tórax
Hallazgos: Árbol tráqueo-bronquial principal permeable. Grandes vasos mediastínicos de trayecto y calibre normal. Pulmones bien insuflados, sin sombras de condensación ni nódulos. Imágenes de aspecto residual en ambos ápices pulmonares. Enfisema paraseptal apical mayor a izquierda. No se observa derrame pleural. No se observa linfonodos mediastínicos aumentados de tamaño. Corazón de tamaño normal. En ventana ósea no se observan signos de lesión ósea traumática ni destructiva.
Impresión: Examen sin evidencias de lesión traumática. Enfisema paraseptal en ambos vértices pulmonares